TOMOGRAFÍA COMPUTADA DE TÓRAX

ANTECEDENTES:
Ca de colon. Control. Se compara con tomografía de febrero de 2015 para comparar.

DESCRIPCIÓN DE HALLAZGOS:
Tráquea y bronquios permeables, de calibre conservado. Parénquima pulmonar sin focos de condensación. Pequeño nódulo 2 - 3 mm en el LSI, sin variaciones. Bandas atelectásicas subsegmentarias basales bilaterales. Superficies pleurales normales, sin derrame. Corazón y grandes vasos sin cambios. No se observan adenopatías hiliares o mediastínicas. Linfonodos cervicales inferiores levemente aumentados de tamaño, sin variaciones con estudio anterior. No se identifican lesiones óseas.

IMPRESIÓN DIAGNÓSTICA:
Pequeño nódulo izquierdo, sin cambios en los controles. Linfonodos cervical inferior levemente aumentados de tamaño, también sin variaciones.